Tomografía computada de tórax

Hallazgos:
Se obtiene contraste adecuado de la arteria pulmonar y sus ramas. El tronco de la arteria pulmonar se observa de calibre normal. Se observa ausencia de contraste en la arteria del lóbulo medio, la que se apreciaba completamente obliterada ya en Angiotac previo de enero de este año. En esa ocasión la arteria se observaba dilatada, concordante con tromboembolismo pulmonar agudo. Actualmente la arteria se observa más bien disminuida de calibre, lo que sugiere cronicidad. Ausencia de contraste en la arteria del segmento basal anterior del lóbulo inferior derecho, la que también se observaba comprometida en el evento anterior. En ambas localizaciones se observa focos de relleno alveolar con broncograma aéreo cuyo diagnostico diferencial incluye hemorragia secundaria a tromboembolismo pulmonar vs neumonia. Cámaras cardíacas de tamaño normal. Derrame pleural de escasa cuantía a derecha.